Descripción de hallazgos: Cánula de traqueostomía bien posicionada. Árbol traqueobronquial principal permeable. Persiste foco de condensación en segmentos basales de lóbulo inferior derecho y condensación atelectásica en segmentos basales de lóbulo inferior izquierdo. Derrame pleural bilateral de leve cuantía mayor a izquierda. No observo neumotórax. Persiste dilatación de la aorta ascendente, que presenta un diámetro de 5 cm sin evidenciarse flap ni imagen de hematoma intramural. Moderada ateromatosis de la aorta y de las arterias coronarias. Corazón de tamaño normal. No hay derrame pericárdico. No observo adenopatías mediastínicas. Sonda enteral por esófago torácico con extremo distal dirigido al abdomen. Vía venosa subclavia izquierda con extremo distal en cava superior, catéter de hemodiálisis yugular derecho con extremo distal también a nivel de la vena cava superior. En cortes abdominales se evidencia signos de daño hepático crónico.
Impresión: Persistencia del foco de condensación basal posterior derecho y atelectasia pasiva basal posterior a izquierda. Leve derrame bilateral. Dilatación de la aorta ascendente. Ateromatosis aortocoronaria.